Tomografía computada de tórax
Hallazgos: Se logra adecuado contraste a nivel de arteria pulmonar y ramas segmentarias. A nivel del tronco de la arteria pulmonar derecha se observa un trombo que se extiende hacia la arteria interlobar derecha, lóbulo inferior y rama del lóbulo medio. Arteria pulmonar a nivel de la bifurcación de calibre normal. Cámaras cardiacas de tamaño normal, sin desviación de septo y con relación VD/VI menor a 1. Árbol tráqueo-bronquial principal permeable. Grandes vasos mediastínicos de trayecto y calibre normal. Pulmones bien insuflados, sin imágenes de condensación ni nódulos. Se observa enfisema paraseptal en los segmentos apicales y centroacinar en localización en segmentos superiores. Bandas atelectásicas bibasales. No se observa derrame pleural. No se observa linfonodos mediastínicos aumentados de tamaño.
Impresión: Tromboembolismo pulmonar del tronco de la arteria pulmonar derecha con extensión a Enfisema pulmonar.